Tomografía computada de tórax

Hallazgos:
Árbol traqueo-bronquial principal permeable. Pequeños nódulos de hasta 3 mm, por ejemplo en ambos lóbulos superiores por (imágenes 48, 50, 65),en lóbulo medio (imagen, 137) y en el lóbulo inferior derecho (imagen 108), estables respecto a estudios previos. No han aparecido otros nódulos. Superficies pleurales y pericardio sin alteraciones. Corazón de tamaño normal. Grandes vasos mediastínicos de calibre y trayecto conservado. Tenues calcificaciones parietales en el cayado aórtico. No se observa adenopatías mediastínicas, hiliares ni axilares. Esqueleto torácico sin lesiones destructivas evidentes. Cambios degenerativos dorsales multisegmentarios, con discreto acuñamiento anterior de cuerpos vertebrales dorsales medios e inferiores.

Impresión:
Pequeños nódulos pulmonares de naturaleza indeterminada, estables.